Tomografía computada de tórax

Antecedentes clínicos de colección peripancreática infectada. Infarto esplénico. Hallazgos. Ascenso diafragmático, mayor en hemidiafragma izquierdo. Tráquea y bronquios de calibre normal, permeables. Secreciones traqueobronquiales. Leve derrame pleural izquierdo. Bandas atelectásicas subsegmentarias en língula, lóbulo inferior izquierdo y en menor medida en lóbulo inferior derecho. No se han agregado áreas de condensación. Corazón de tamaño normal. Arteria pulmonar de calibre conservado. Aorta de calibre normal, levemente elongada. No se identifican adenopatías en mediastino. Linfonodos prevasculares de 5 mm. Con alteración de la impregnación. No se identifican lesiones óseas.

Impresión diagnóstica:
Leve derrame pleural izquierdo asociado a atelectasia basal. Ascenso diafragmático mayor a izquierda.